Informe de TC de tórax
Hallazgos: Insuflación pulmonar adecuada, Nódulo subpleural de 5 mm de diámetro en el segmento ápico-posterior del lóbulo superior izquierdo. Nódulo de 2 mm en el segmento apicoposterior del lóbulo superior izquierdo. Nódulo subpleural de 4 mm de diámetro en el segmento basal anterior del lóbulo inferior derecho. Árbol traqueobronquial principal permeable. Estructuras vasculares mediastínicas sin alteraciones. No se observan linfonodos mediastínicos aumentados de tamaño. Cámaras cardiacas de tamaño normal.
Impresión diagnóstica: Pequeños nódulos pulmonares de naturaleza indeterminada en los segmentos mencionados.